Hallazgos:
Se observa en aspecto posterolateral derecho de la tráquea un pequeño divertículo de 7 mm (Imagen 30). Árbol tráqueo-bronquial permeable. Nódulos subpleurales en segmento medial del lóbulo medio y basal posterior del lóbulo inferior izquierdo de 4 mm de diámetro, sugerentes de linfonodos intrapulmonares. Pequeño nódulo en vidrio esmerilado de 4 mm en el segmento apical del lóbulo superior derecho (imagen 96), inespecífico y sin cambios. Sin imágenes de condensación. Superficies pleurales y pericardio sin alteraciones. Corazón de tamaño normal. Grandes vasos mediastínicos de trayecto y calibre normales. No se observa linfonodos mediastínicos aumentados de tamaño. Esqueleto torácico sin lesiones.

Impresión diagnóstica:
Sin evidencias de diseminación secundaria.